INFORME DE TC DE TÓRAX

HALLAZGOS:
Vía aérea principal permeable. No se observa focos de condensación ni nódulos pulmonares sospechosos. Leve engrosamiento del intersticio axial y tenue vidrio esmerilado difuso bilateral de predominio central. Moderado derrame pleural bilateral, con densidad de agua, sin signos de organización. Atelectasia parcial de los lóbulos inferiores, asociada al derrame. Grandes vasos del mediastino permeables y de calibre conservado. Catéter central derecho con extremo distal en vena cava superior. Corazón de tamaño normal. Leve derrame pericárdico. No se identifica adenopatías mediastínicas. Sonda enteral avanzada a abdomen. Tiroides aumentada de tamaño, con nódulo hipodenso en el lóbulo izquierdo de 9 mm. Esqueleto torácico sin lesiones traumáticas o infiltrativas.

IMPRESIÓN:
Derrame pleural bilateral moderado. Algunos signos de congestión pulmonar. Leve derrame pericárdico. Bocio leve y nódulo tiroideo izquierdo.